TC de tórax

Descripción de hallazgos:
Examen limitado por presencia de abundantes artefactos de movimiento respiratorio e hipoinsuflación. Adecuada opacificación de la arteria pulmonar y sus ramas, sin observar defectos endoluminales comatibles con trombos Tronco de la arteria pulmonar de 23 mm de diámetro. Relación VD/VI < 1. Ambos valores en rango normal. Extenso compromiso ateromatoso parcialmente calcificado de la aorta torácica y sus ramas coronarias y troncos supraaorticos, con placas irregulares y ulceradas a nivel de cayado y aorta descendente Corazón de tamaño normal. Leve hipertrofia concéntrica del VI. No se observa derrame pericárdico. No se observan linfonodos mediastínicos aumentados de tamaño. Extenso enfisema centrolobulillar y paraseptal bilateral, mayor hacia los lóbulos superiores. Algunos pequeños focos de condensación y vidrio esmerilado bibasales. No se observan nódulos mayores de 4 mm de aspecto sospechoso. No se observa derrame pleural. Esqueleto torácico sin lesiones óseas destructivas. Cambios degenerativos multisegmentarios de la columna dorsal. Pequeña hernia hiatal por deslizamiento Quistes hepático y renal derecho de 19 y 11 mm, respectivamente.

Impresión diagnóstica:
Extenso enfisema pulmonar bilateral. Ateromatosis aortocoronaria con placas irregulares y ulceradas en cayado y aorta descendente. Leve hipertrofia concéntrica del VI Pequeña hernia hiatal por deslizamiento. Quistes hepático y renal derecho.